Tomografía computada de tórax

Hallazgos:
Examen con artefacto de movimiento respiratorio. Vía aérea principal permeable. Engrosamiento bronquial. Atelectasias segmentarias basales izquierdas y subsegmentarias basales derechas. No se observa imágenes de condensación Nódulos sólidos de 3 mm en segmento apicoposterior del LSI (imagen 85) y otro en el segmento lateral del LM (imagen 228) Pequeños nódulos calcificados en segmentos basales del LII y uno en segmento apical del LSD, benignos. No se observa derrame pleural. Pericardio sin alteraciones. Corazón de tamaño nuevamente aumentado. Placas cálcicas en arterias coronarias. Grandes vasos mediastínicos de trayecto y calibre normal. Ateromatosis cálcica de aorta en todos sus segmentos y de vasos supraaórticos. No se observa linfonodos aumentados de tamaño. Esqueleto torácico sin lesiones infiltrativas ni traumáticas evidentes. En lumen vesicular se observa múltiples cálculos calcificados. Nódulos hipodensos hepáticos de aspecto quístico en lóbulo izquierdo de 12 mm y renales izquierdos de hasta 15 mm.

Impresión:
Pequeños nódulos en LSI y LM, inespecíficos. Atelectasias de lóbulos inferiores, mayor a izquierda. Cardiomegalia. Ateromatosis aortocoronaria y de vasos supraaórticos. Colelitiasis.